Informe de TC de tórax
Hallazgos: Árbol traqueo-bronquial principal permeable. Pulmones sin imágenes de condensación. Se observan múltiples nódulos pulmonares, a modo de ejemplo nódulo sólido de 4 mm en el segmento basal posterior del LII (imagen 271). Nódulo de 6 mm en el segmento medial del lóbulo medio (imagen 151). Patrón reticular fino de predominio periférico en lóbulos inferiores de ambos pulmones, mayor a derecha, sin evidencia de bronquiectasias ni panal. Superficies pleurales y pericardio sin alteraciones. Corazón de tamaño normal. Grandes vasos mediastínicos de trayecto y calibre normales. No se observan linfonodos mediastínicos aumentados de tamaño. Esqueleto torácico sin lesiones traumáticas ni infiltrativas evidentes.
Impresión: Nódulos pulmonares bilaterales, inespecíficos. Fino patrón reticular sugerente de enfermedad pulmonar intersticial, sin elementos de especificidad.